TC de tórax

Descripción de hallazgos:
Tráquea y bronquios principales permeables. Pulmones de arquitectura conservada, no se observa condensaciones. Bandas atelectásicas bibasales. Nódulos sólidos del segmento apicoposterior del lóbulo superior izquierdo de 2 mm (imagen 84), de la língula de 3 mm (imagen 183), de segmento anterior del lóbulo superior derecho de 2 mm (imagen 101), cavitado en el segmento posterior del lóbulo superior derecho de 3 mm (117), del segmento lateral del lóbulo medio de 2 mm (imagen 189), del segmento superior del lóbulo inferior izquierdo de 3 mm (imagen 185) y cisural derecho de 5 mm (imagen 179), todos sin cambios significativos respecto a estudios previos. No se observa linfonodos aumentados de tamaño. Superficies pleurales sin engrosamiento. Derrame pleural laminar bilateral. No se identifica derrame pericárdico. Corazón de tamaño aumentado, con relación VD/VI mayor a 1. Ateromatosis coronaria. Ateromatosis aórtica y de vasos supraaórticos. Aumento de calibre de la aorta ascendente de hasta 44 mm, descrita en exámenes previos. Arteria subclavia derecha aberrante, como variante anatómica. Tronco de la arteria pulmonar normal, mide 24 mm. Ya no están presentes los defectos de llenado en el árbol arterial pulmonar derecho. Signos de trombosis venosa crónica yugular interna y braquiocefálica izquierdas, así como de parte de la vena subclavia izquierda. Esqueleto torácico sin lesiones infiltrativas. Espondilosis multisegmentaria. Catéter de reservorio en región pectoral derecha, con extremo distal de catéter en vena subclavia derecha. Pequeño nódulo tiroideo derecho, sin cambios.

Impresión diagnóstica:
Control de nódulos pulmonares, estables. Derrame pleural laminar bilateral. Cardiomegalia, a expensas de ventrículo derecho. Ateromatosis coronaria, aórtica y de vasos supraaórticos. Dilatación de aorta ascendente. Signos de trombosis venosa crónica yugular y braquiocefálica izquierdas.